Informe de TC de tórax

Antecedentes clínicos de traumatismo cerrado de tórax. Hallazgos. Vía aérea principal permeable. Bandas parenquimatosas retractiles en lóbulo superior derecho y segmento superior del lóbulo inferior ipsilateral, de aspecto residual. Nódulo sólido en el segmento lateral del lóbulo medio periférico de 5 mm (imagen 125). No se identifican áreas de condensación. Quiste pulmonar de pared fina en la língula de 10mm, inespecífico. Algunas opacidades en vidrio esmerilado peribroncovasculares en el pulmón derecho. No se identifica derrame pleural. Corazón de tamaño normal. Grandes vasos mediastínicos de calibre normal. Calcificaciones parietales aórticas. No se identifica adenopatías en mediastino. Fractura conminuta del tercio lateral de la clavícula izquierda, con impactación de los fragmentos óseos principales. Secuelas de fracturas costales anteriores bilaterales. Fractura y acuñamiento anterior del cuerpo vertebral de T12, con leve compromiso muro posterior y pequeño fragmento óseo en el aspecto posterior de la plataforma superior, con mínimo desplazamiento del muro vertebral posterior.

Impresión diagnóstica:
Nódulo pulmonar del lóbulo medio, de naturaleza indeterminada. Opacidades en vidrio esmerilado pulmonares derechas, inespecíficas, pudieran ser de origen inflamatorio. Ateromatosis aórtica. Fractura clavicular izquierda y fractura vertebral de T12, según lo descrito.